Informe de TC de tórax
Hallazgos: Examen técnicamente adecuado, con buena opacificación de la arteria pulmonar y sus ramas. No se identifica defectos de llene sugerentes de trombos. Cámaras cardíacas de tamaño conservado, con relación VD/VI < a 1. Tronco de la arteria pulmonar mide 23 mm. Grandes vasos mediastínicos de calibre y trayecto normales. Placas de ateroma cálcicas en aorta y troncos supraaórticos. No se han agregado adenopatías mediastínicas. Superficies pleurales y pericardio sin alteraciones. Vía aérea central permeable. Leve aumento en la extensión de los focos neumónicos bilaterales, actualmente con predominio del componente condensante y, en menor medida, del vidrio esmerilado. Persiste engrosamiento septal con áreas en empedrado. No se observa lesiones óseas destructivas. Cambios degenerativos multisegmentarios de la columna cervico-dorsal. Granulomas calcificados hepatoesplénicos.
Impresión: Examen sin evidencia de tromboembolismo pulmonar. Leve mayor extensión y significativa condensación de los focos neumónicos bilaterales. Resto sin cambios significativos.